HALLAZGOS: Árbol tráqueo-bronquial principal permeable. Grandes vasos mediastínicos de calibre y trayecto normal. Bandas atelectásicas en lóbulo medio y basal derecho. No se observa imágenes de condensación ni nódulos. No se observa linfonodos mediastínicos aumentados de tamaño. No se observa derrame pleural. Leve engrosamiento a nivel del seno costofrénico derecho, probablemente residual. Corazón de tamaño normal. No se observa derrame pericárdico.
IMPRESIÓN: Bandas atelectásicas derechas. Imagen compatible con adherencia pleural derecha.